Tomografía computada de tórax

Descripción de hallazgos:
Vía aérea principal permeable, de calibre normal, leve engrosamiento difuso de las paredes bronquiales. No se observa focos de condensación ni nódulos pulmonares de aspecto sospechoso. Derrame pleural laminar izquierdo. Grandes vasos mediastínicos de calibre normal. Calcificaciones parietales aórticas y coronarias, cambios de cirugía de revascularización miocárdica. Corazón aumentado de tamaño por dilatación del VI, reemplazo adiposo septo - apical del ventrículo izquierdo. No se observa derrame pericárdico. No se observaron linfonodos mayores de 10 mm. Disminución difusa de la densidad hepática. Sin lesiones óseas de carácter agresivo. Alambres de esternotomía continuos. Clips metálicos en relación a los vasos subclavios derechos.

Impresión diagnóstica:
Dilatación ventricular izquierda. Ateromatosis aortocoronaria. Derrame pleural laminar izquierdo. Esteatosis hepática difusa.